INFORME DE TC DE TÓRAX
HALLAZGOS: Examen técnicamente limitado por artefacto de movimiento respiratorio e hipoinsuflación pulmonar. Adecuada opacificación de la arteria pulmonar y sus ramas centrales, no identificando en estas últimas defecto de llene, sugerente de trombos. En estas condiciones no es posible evaluar defectos de llene en las ramas segmentarias. El tronco de la arteria pulmonar es de calibre conservado, mide 21 mm de diámetro. Restantes grandes vasos mediastínicos de calibre conservados. Escasa ateromatosis calcificada aórtica. Arterias bronquiales de calibre normal. Corazón de tamaño normal. No se reconoce signos de sobrecarga ventricular derecha. No se observa derrame pericárdico. Atelectasia lobar inferior izquierda y condensación global de este lóbulo. Numerosas opacidades centrolobulillares y focos de condensacion parchados bilaterales más confluentes en el segmento apicoposterior de lóbulo superior izquierdo. Vía aérea central permeable. Aumento de grosor del intersticio axial peribroncovascular.Adenopatías mediastínicas hasta 11 mm. Esqueleto sin lesiones traumáticas o infiltrativas. Adenopatías en el hilio hepático y linfonodos prominentes en el ligamento gastrohepático.
IMPRESIÓN: Sin evidencias de tromboembolía pulmonar en ramas centrales. Focos de condensacion bilaterales. Dentro del diagnóstico diferencial considerar etiología inflamatoria-infecciosa o hemorrágica. Atelectasia y condensacion global del LII.